Descripción de hallazgos:
Árbol traqueo-bronquial principal permeable. Campos pulmonares sin imágenes de condensación. Nódulo calcificado de 9 mm en el lóbulo medio. Pequeñas áreas de enfisema centrolobulillar en el segmento superior del LID. Superficies pleurales y pericardio sin alteraciones. Corazón de tamaño normal. Grandes vasos mediastínicos de trayecto y calibre normales. Ateromatosis calcificada aortica y coronaria. No se observan linfonodos mediastínicos aumentados de tamaño. Esqueleto torácico sin lesiones traumáticas ni infiltrativas evidentes.

Impresión:
Ateromatosis calcificada aortica y coronaria. Nódulo completamente calcificado del lóbulo medio.